Tomografía computada de tórax

Descripción de hallazgos:
Vía aérea principal permeable. No se observa imágenes de condensación. No se observa derrame pleural. Grandes vasos mediastínicos de calibre normal. Corazón de tamaño normal. Linfonodos de tamaño normal. Linfonodos supra claviculares izquierdos de hasta 11 mm. Pequeña hernia diafragmática posterior derecha con contenido adiposo. Imágenes focales hepáticas hipodensa de 3 mm en segmento VII e hipervascular de 3 mm en segmento VIII.

Impresión diagnóstica:
Linfonodos supraclaviculares izquierdos levemente aumentados de tamaño.